TC de tórax

Hallazgos:
Árbol traqueo-bronquial principal permeable. Pulmones hiperinsuflados, sin imágenes de condensación ni nódulos mayores de 4mm. Leve enfisema centrolobulillar bilateral y una imagen quística de 34mm en segmento basal lateral izquierdo. Superficies pleurales y pericardio sin alteraciones. Corazón de tamaño normal. Grandes vasos mediastínicos de trayecto y calibre normales. Pequeñas placas ateromatosas calcificadas en arco aórtico y tronco braquiocefálico derecho. El tronco de la arteria pulmonar mide 22mm de diámetro. No se observan linfonodos mediastínicos aumentados de tamaño. Esqueleto torácico sin lesiones de aspecto agresivo Nódulo tiroídeo izquierdo de 9mm.

Impresión:
Enfisema pulmonar leve.